Informe de TC de tórax

Descripción de hallazgos:
Árbol traqueo-bronquial principal permeable. Pulmones sin imágenes de condensación ni nódulos sospechosos. Han disminuido las opacidades en vidrio esmerilado descritas previamente, persisten unas escasas a derecha. Superficies pleurales y pericardio sin alteraciones. Corazón de tamaño normal. Grandes vasos mediastínicos de trayecto y calibre normales. No se observa linfonodos mediastínicos aumentados de tamaño. Esqueleto torácico sin lesiones traumáticas ni infiltrativas evidentes. Disminución difusa de la densidad hepática, compatible con esteatosis

Impresión:
Disminución de las opacidades en vidrio esmerilado pulmonares derechas, en contexto de resolución de compromiso inflamatorio - infeccioso descrito previamente.